TC DE TÓRAX

DESCRIPCIÓN DE HALLAZGOS:
Vía venosa central derecha con su extremo en vena cava superior. Sonda enteral con su extremo infradiafragmático. Pulmones hipoinsuflados. Tráquea y bronquios principales permeables, con algunas secreciones en bronquio fuente y ocupación completa por contenido hipodenso de los bronquios segmentarios del lóbulo inferior a derecha. Moderado enfisema centrolobulillar y paraseptal, de predominio en lóbulos superiores. Atelectasia de gran parte del lóbulo inferior derecho y parcial del lóbulo inferior izquierdo y de las regiones posteriores del lóbulo superior derecho. Derrame pleural bilateral, de moderada cuantía a derecha y leve a izquierda, con densidad de líquido, sin signos de loculación. No se observa nódulos pulmonares sospechosos. Corazón de tamaño normal. Derrame pericárdico leve. Grandes vasos mediastínicos de calibre conservado, permeables. El tronco de la arteria pulmonar mide 24 mm. Placas de ateroma calcificadas en aorta torácica, ramas supraaórticas y arterias coronarias. No se identifica linfonodos mediastínicos aumentados de tamaño. Fracturas costales bilaterales consolidadas.

IMPRESIÓN:
Derrame pleural bilateral, de moderada cuantía derecha y leve a izquierda. Atelectasias bibasales, con signos de obstrucción bronquial segmentaria en el lóbulo inferior derecho. Moderado enfisema pulmonar. Derrame pericárdico laminar. Arterioesclerosis aortocoronaria y de troncos supraaórticos.